Hallazgos: Vía aérea principal permeable. Traqueostomía, bien situada. La opacidad con contenido líquido del segmento anterior del lóbulo superior derecho actualmente corresponder a una cavidad de paredes finas bien delimitada de aproximadamente 35 x 20 mm, con gas en su interior. Opacidades alargadas en el segmento apicoposterior de lóbulo superior izquierdo de aspecto residual. Nódulos subpleurales de 8 mm en el lóbulo superior izquierdo (imagen 56) de leve menor tamaño (medía 9 mm). Atelectasias subsegmentarias basales anteriores del lóbulo inferior derecho. No se observa focos de condensación. No se observa derrame pleural. Grandes vasos mediastínicos permeables y de calibre conservado. Aumento de tamaño del VI. Linfonodos mediastínicos menores de 10 mm. Esqueleto torácico sin lesiones destructivas.
Impresión: Cavidad aérea de lóbulo superior derecho de aspecto residual. Pequeños nódulos pulmonares bilaterales. Dilatación ventricular izquierda.